Hallazgos:
Se observa bronquiectasias cilíndricas en ambos lóbulos superiores, con algunas densidades centrolobulillares, con configuración en árbol en brote, que pueden corresponder a impactación mucosa o infección. En el segmento anterior del lóbulo superior derecho se observa una zona aislada de menor atenuación, que sugiere compromiso enfisematoso. El árbol traqueo bronquial principal se observa permeable. Abundantes placas calcificadas en las paredes aórticas. Escasas calcificaciones en el plano valvular aórtico. Abundantes placas calcificadas en arterias coronarias. Engrosamiento peripárdico.

Impresión:
Bronquiectasias cilindricas en los segmentos mencionados. Densidades centrolobulillares compatibles con enfermedad de la via aérea pequeña. No es posible descartar la posiblilidad de TBC. Escasa zona localizada de enfisema en el lóbulo superior derecho.